Tomografía computada de tórax

Descripción de hallazgos:
Árbol traqueo-bronquial principal permeable. Secreciones bronquiales en tráquea y bronquio fuente derecho. Engrosamiento parietal difuso de bronquios lobares y segmentarios. Pulmones adecuadamente insuflados. Numerosos nódulos centrolobulillares, mayormente en vidrio esmerilado, entre 1 y 3 mm, de distribución periférica y central, con mayor predominio en las zonas superiores. No se observan focos de condensación ni nódulos sospechos.. Corazón de tamaño normal. Cambios post-quirúrgicos de cirugía de revascularización miocárdica. Alambres de esternotomía continuos. Calcificaciones en aorta, coronarias y en troncos supra-aórticos. Grandes vasos mediastínicos de trayecto y calibre normales. No se observan linfonodos mediastínicos aumentados de tamaño. Esqueleto torácico sin lesiones de aspecto agresivas.

Impresión:
Sin evidencia de diseminación intratorácica de su enfermedad de base. Pequeños nódulos centrolobulillares y discreto engrosamiento parietal de bronquios lobares y segmentarios, posiblemente relacionado a hábito tabáquico.